INFORME DE TC DE TÓRAX

DESCRIPCIÓN DE HALLAZGOS:
Examen técnicamente adecuado, con buena opacificación de ramas. No se observan defectos de lleno sugerentes sugerentes de trombos. Tronco de la arteria pulmonar mide 33 mm. Restantes grandes vasos mediastínicos normal. Origen común de tronco braquiocefálico derecho y carótida común izquierda como variante. Leve derrame pleural izquierdo y laminar derecho. Cámaras cardíacas de tamaño conservado, con adecuada relación ventricular. Moderado derrame pericárdico. No se observa adenopatías mediastínicas. Adenopatías axilares bilaterales, la de mayor tamaño mide 30 x 16 mm a derecha. Vía aérea central permeable. No se observan focos de condensación ni nódulos sospechosos. Catéter venoso de inserción periférica derecho con extremo distal en vena cava superior. No se observa lesiones óseas de aspecto agresivo.

IMPRESIÓN:
Sin evidencia de tromboembolismo pulmonar. Leve derrame pleural bilateral y moderado derrame pericárdico, posiblemente en contexto de serositis secundaria a patología de base. Dilatación del tronco de la arteria pulmonar sugerente de hipertensión pulmonar. Adenopatías axilares bilaterales, inespecíficas.